Informe de TC de tórax
Hallazgos: Lesiones nodulares cavitadas en el lóbulo superior derecho. La de mayor tamaño mide aproximadamente 6 cm de diámetro, de contornos anfractuosos, posiblemente resultado de la confluencia de lesiones de menor tamaño. Varias de ellas se observan comunicadas a la vía aérea. En el segmento superior del lobulo inferior derecho y en el segmento anterior del lobulo superior izquierdo se observa también pequeños nódulos cavitados de las mismas características. Imágenes centrolobulillares con configuración en arbol en brote en el parénquima pulmonar adyacente asi como en segmentos basales del lobulo inferior derecho y lobulo medio. Grandes vasos mediastínicos de trayecto y calibre normal. Linfonodos mediastínicos paratraqueales derechos aumentados de tamaño (15 mm aproximadamente). Corazón de tamaño normal.
Impresión: Los hallazgos descritos son altamente sugerentes de patología pulmonar infecciosa diseminada por via broncógena. Considerar TBC como primera posibilidad.